TC DE TÓRAX

HALLAZGOS:
Árbol tráqueo-bronquial principal permeable. Pulmones hipo insuflados. Banda atelectasica en el segmento anterior del LSD. No se observa nódulos pulmonares. Tronco de la arteria pulmonar discretamente dilatado, Trombos parcialmente oclusivos en ambas arterias interlobares, extendiendose hacia ramas segmentarias de los lóbulos inferiores. No se observa derrame pleural. No se observa linfonodos mediastínicos aumentados de tamaño. Corazón de tamaño normal. Relacion VD/VI menor a 1.

IMPRESIÓN:
Sin evidencias de extensión intratorácica de su enfermedad de base. Tromboembolismo pulmonar, sin evidencias de sobrecarga del VD.